Tomografía computada de tórax

Descripción de hallazgos:
Árbol traqueo bronquial principal permeable. Han aparecido pequeños focos de atenuación en vidrio esmerilado en el segmento posterior de LSD y medial del LM. Nódulo en vidrio esmerilado de 4 mm en el segmento lateral del lóbulo inferior izquierdo (imagen 108), sin cambios significativos con respecto a estudio previo. Nódulo solido poligonal en el segmento medial del lóbulo medio (imagen 99), con aspecto de linfonodo, sin cambios.. Engrosamientos pleurales apicales de aspecto residual. Pericardio sin alteraciones. Corazón de tamaño normal. Grandes vasos mediastínicos de trayecto y calibre normales. No se observan linfonodos mediastínicos aumentados de tamaño. Esqueleto torácico sin lesiones osteolíticas. Leve espondilosis dorsal.

Impresión diagnóstica:
Nódulos pulmonares estables en tamaño. Focos de atenuación en vidrio esmerilado de aparición reciente, compatibles con focos inflamatorios. Resto del estudio sin cambios significativos con respecto a examen previo.